Informe de TC de tórax

Hallazgos:
Se logra adecuado contraste a nivel de arteria pulmonar y sus ramas segmentarias. No se observan defectos de llene sugerentes de trombos. Arteria pulmonar a nivel de la bifurcación de calibre normal. Cámaras cardiacas de tamaño normal, sin desviación de septo y con relación VD/VI menor a 1. No se observa derrame pericárdico. Árbol tráqueo-bronquial principal permeable. Llama la atención discreta irregularidad de la pared de los bronquios segmentarios a nivel bilateral. Pulmones bien insuflados. En el segmento apical del LSD se observa una imagen con densidad en vidrio esmerilado asociado a engrosamiento de la pared del bronquio segmentario y obliteración parcial de éste. Discreto patrón de atenuación en mosaico hacia las bases pulmonares. Grandes vasos mediastínicos de trayecto y calibre normal. No se observa derrame pleural. No se observa linfonodos mediastínicos aumentados de tamaño.

Impresión:
Examen sin evidencias de tromboembolismo pulmonar. Signos de enfermedad de la vía aérea pulmonar, con imagen de densidad en vidrio esmerilado a nivel del LSD que puede corresponder a un discreto foco de hemorragia alveolar.